Descripción de hallazgos:
Se logra adecuado contraste a nivel de arteria pulmonar y sus ramas segmentarias. Defecto de llene central y dilatación vascular, sugerente de trombo de aspecto reciente para una rama subsegmentaria basal posterior del LID. También existen otros defectos de llene central y otras lineales, posiblemente antiguos, para ramas del segmento basal posterior de lóbulo inferior izquierdo. Dilatación del tronco de la arteria pulmonar de hasta 32 mm, de las ramas principales derecha e izquierda y de ramas segmentarias bilaterales, estas últimas de aspecto tortuoso y que se afinan rápidamente hacia distal. No identifico las ramas de la arteria pulmonar para el lóbulo medio. Patrón de atenuación en mosaico de predominio central y en lóbulos superiores, con algunas zonas de menor representación vascular pulmonar. Adecuada relación de las cámaras ventriculares, sin signos evidentes de sobrecarga ventricular derecha. Relación VD/VI menor a 1. Imagen sospechosa de trombo adosado a la pared de la orejuela izquierda. Dilatación de la aurícula izquierda, mide al menos 33 cm2. Pericardio fino, sin derrame. Mínimo derrame pleural izquierdo. Aorta torácica de calibre normal, con ateromatosis calcificada. Árbol tráqueo-bronquial principal permeable. Pulmones poco insuflados. No se observa linfonodos mediastínicos aumentados de tamaño. Esqueleto óseo torácico muestra disminución difusa de la densidad ósea, fracturas antiguas por insuficiencia de cuerpos vertebrales dorsales y lumbares y otra fractura antigua del manubrio esternal.

Impresión:
Tromboembolismo pulmonar subsegmentario bilateral para segmentos posteriores de ambos lóbulos inferiores, de aspecto reciente, sin signos de sobrecarga ventricular derecha. Dilatación del tronco de la arteria pulmonar y de ramas principales intrapulmonares, falta de representación de ramas arteriales del lóbulo medio, como hallazgos que sugieren hipertensión arterial pulmonar crónica el contexto de enfermedad tromboembólica crónica. Patrón de atenuación en mosaico a considerar el contexto de enfermedad vascular pulmonar crónica. Leve dilatación de la AI, con imagen sospechosa de trombo en orejuela. Ateromatosis aórtica.